TC de tórax

Hallazgos:
Se obtiene contraste adecuado de la arteria pulmonar y sus ramas. Tronco de la arteria pulmonar de calibre normal. Defecto de llene en rama del segmento basal posterior del lobulo inferior derecho, compatible con trombo. Camaras cardiacas de tamaño normal. Relación VD/VI menor a 1. Banda densa periferica en el segmento basal posterior del lóbulo inferior izquierdo. No se observa derrame pleural. No se observa derrame pericardico.